HALLAZGOS:
Árbol tráqueo bronquial principal permeable. La lesión primaria ubicada en el segmento basal posterior del lóbulo inferior derecho, persiste de similar tamaño y demás características, alcanzando un diámetro antero posterior de 4 cm y transversal de 1,9 cm. Persisten dos pequeños nódulos en el lóbulo superior izquierdo, segmento ápico posterior, de 2 mm aproximadamente cada uno. En el presente control no se visualiza dos nódulos descritos en segmento anterior de este mismo lóbulo. En el segmento basal posterior del lóbulo inferior derecho persiste un nódulo de 3 mm. Persisten lesiones escleróticas vertebrales y esternales, sin variaciones significativas ni presencia de fractura patológica. No observo derrame pleural. No observo adenopatías mediastínicas. Persiste dilatación del tronco de la arteria pulmonar.

IMPRESIÓN DIAGNÓSTICA:
Control de Ca pulmonar, sin variación significativa de tamaño de la lesión principal. La mayoría de los nódulos pulmonares permanece estable, hay dos nódulos diminutos descritos en el estudio previo en el lóbulo superior izquierdo , segmento anterior que en el examen actual no son visibles. Lesiones escleróticas vertebrales y esternales sin variación.